TC DE TÓRAX

DESCRIPCIÓN DE HALLAZGOS:
Árbol traqueo-bronquial principal permeable. Imagen densa lineal endoluminal en la tráquea distal que puede corresponder a secreciones. Dos nódulos calcificados de hasta 5 mm en los segmentos basal lateral y basal anteromedial del lóbulo inferior izquierdo, benignos. Pequeño nódulo adosado a la pleura de 3 mm en el segmento ápico-posterior del lóbulo superior izquierdo. No se observan imágenes de condensación. Mínimo enfisema paraseptal bilateral. Bandas atelectásicas subsegmetarias en lóbulo medio. Superficies pleurales y pericardio sin alteraciones. Vasos mediastínicos principales de trayecto y calibre normales. Ateromatosis aórtica y de vasos supra aórticos. Corazón de tamaño normal. Calcificaciones coronarias. Linfonodo paracardiaco derecho de 6 mm. Linfonodo calcificado subcarinal de 7 mm. El resto de los linfonodos presenta tamaño y características normales. No se observan lesiones óseas traumáticas ni destructivas en el esqueleto toráxico.

IMPRESIÓN:
Estudio sin evidencia de diseminación intratoráxica de primario conocido. Enfisema pulmonar leve. Ateromatosis aorto-coronaria y de vasos supra aórticos.